Tomografía computada de tórax
Hallazgos: Masa mediastínica izquierda, de similar aspecto que en tomografía previa, con áreas más hipodensas e imágenes vasculares en su interior, la cual ha aumentado de tamaño, actualmente mide 14 x 16 x 23 cm en sus diámetros antero posterior, transverso y longitudinal respectivamente. Dicha masa ocupa prácticamente todo el hemitórax izquierdo con compresión de rama pulmonar izquierda bronquio principal izquierdo, aorta descendente y lóbulos superior izquierdo e inferior izquierdo, similar a estudio previo. Masa paracardiaca izquierda de leve menor tamaño, actualmente mide 34mm de diñametro mayor. Han aparecido múltiples imágenes nodulares subpleurales e intraparenquimatosas redondeadas de hasta 10 mm, algunas sólidas y en vidrio esmerilado, de mayor número y tamaño que en estudio previo. Leve derrame pleural izquierdo. No se identifican adenopatías mediastínicas. Grandes vasos permeables. Desplazamiento y disminución de calibre por compresión de arterias y venas pulmonares. Corazón desplazado hacia anterior con disminución de diámetro de ambos ventrículos. Persisten bandas parenquimatosas retráctiles asociadas a bronquiectasias por tracción del segmento ápico-posterior del lóbulo superior izquierdo. No se observa lesiones óseas evidentes. Reservorio de quimioterapia subcutáneo sobre pectoral derecho con extremo distal en aurícula derecha.
Impresión: Masa mediastínica izquierda, de mayor tamaño respecto a estudio previo. Nódulos pulmonares derechos de mayor número y tamaño Leve disminución de tamaño de masa paracardíaca izquierda. Resto de estudio sin hallazgos nuevos que consignar.